Tomografía computada de tórax

Descripción de hallazgos:
Aorta torácica de trayecto y calibre conservado en todos sus segmentos, en este estudio no gatillado. No se observa imágenes parietales hiperdensas ni flap de disección. No se observa alteraciones periaórticas. Los troncos supraaórticos presentan trayecto y calibre conservados. Tronco de la arteria pulmonar mide 24 mm de diámetro, permeable. Corazón de tamaño normal. Pericardio sin alteraciones. No se identifican linfonodos mediastínicos aumentados de tamaño. Árbol traqueo-bronquial principal permeable. Pulmones sin focos de condensación. No se identifican nódulos pulmonares sospechosos. Superficies pleurales sin alteraciones. Esqueleto torácico sin lesiones destructivas.

Impresión:
Estudio tomográfico de aorta torácica sin hallazgos patológicos.